Hallazgos: Árbol tráqueo-bronquial principal permeable. Grandes vasos mediastínicos de calibre normal. Como variante anatómica existe arteria subclavia derecha aberrante. Pulmones bien insuflados. Existen imágenes en vidrio esmerilado y condensaciones perifericas bilaterales, además de condensación perobroncovascular en relación a segmentos basales del LID. Ha disminuido la extensión del compromiso, sin embargo ha aumentado la densidad de los focos pulmonares. Derrame pleural derecho de menor cuantía que en estudio previo, el izquierdo es laminar. No se observa linfonodos mediastínicos mayores de 10mm. Corazón de tamaño normal. Sonda enteral avanzada a abdomen.
Impresión: Leve disminución de la extensión del compromiso pulmonar al comparar con examen previo. Sus características evolutivas plantean la posibilidad una respuesta inflamatoria inespecífica-neumonía organizada y compromiso infeccioso. Disminución del derrame pleural.